TC de tórax
Descripción de hallazgos: Traquea y bronquios principales permeables y de grosor normal. Grandes vasos de trayecto y calibre normal. Pulmones adecuadamente insuflados, sin imágenes de condensación. Nódulo calcificado de 10x20 mm, en segmento apicoposterior del lóbulo superior izquierdo, asociado a bandas cicatriciales y a pequeños nódulos calcificados adyacentes, el mayor de 6 mm secuelar. Nódulos calcificados en lóbulo superior derecho. Leve dilatación bronquial en lóbulos superiores mayor a izquierda. Atelectasia plana basal izquierda. Calcificaciones aorticas. No se observa derrame pleural ni neumotórax. Corazón de tamaño normal. Linfonodos mediastínicos de tamaño normal. Elemento metálico en lecho vesicular.
Impresión: Granulomas y cambios cicatriciales de aspecto secuelar. Ateromatosis aortica.